Tomografía computada de tórax

Descripción de hallazgos:
Tráquea y bronquios principales permeables, de calibre normal. Áreas de vidrio esmerilado bilateral y simétrico en las bases pulmonares, asociado a bronquiectasias por tracción y a algunos quistes, con distribución homogénea. También se observa vidrio esmerilado y bronquiolectasias por tracción subpleurales en los restantes lóbulos. Presenta área de similares características aunque de menor cuantía en las regiones anteriores de los lóbulos superiores, especialmente a derecha. Disminución de volumen de los lóbulos inferiores. No se observa foco de condensación, derrame pleural ni neumotórax. Tampoco nódulos de morfología sospechosa. Dilatación del esófago en todo su trayecto intratorácico. No se observa adenopatías mediastínicas. Corazón de tamaño normal. Sin derrame pericárdico. Calcificaciones en las arterias coronarias. Grandes vasos mediastínicos de trayecto calibre conservado. No se observan lesiones óseas infiltrativas traumáticas esqueleto torácico. Leves cambios degenerativos en columna dorsal.

Impresión diagnóstica:
Fibrosis pulmonar con patrón compatible con NSIP fibrosa. Dilatación del esófago torácico. Ateromatosis coronaria.